Tomografía computada de tórax

Descripción de hallazgos:
Examen técnicamente adecuado, con buena opacificación de la arteria pulmonar y sus ramas. Defectos de leve luminales centrales compatibles con trombos en las ramas de la arteria pulmonar para los segmentos basal posterior y basal medial del lóbulo inferior derecho y basal lateral del lóbulo inferior izquierdo. Tronco de la arteria pulmonar de 22 mm de diámetro. Cámaras cardiacas con relación VD/VI < 1. Grandes vasos mediastínicos de calibre normal. No se observan linfonodos mediastínicos aumentados de tamaño. Superficies pleurales y pericardio sin alteraciones. Árbol traqueo-bronquial principal permeable. Pulmones adecuadamente insuflados, sin imágenes de condensación. Persisten sin cambios significativos los nódulos pulmonares y las adenopatías hiliares bilaterales, y la discreta disminución de altura del cuerpo de T12. Esqueleto torácico sin lesiones infiltrativas evidentes.

Impresión:
Tromboembolismo pulmonar bilateral segmentario, sin signos de sobrecarga del VD. Nódulos pulmonares y adenopatías sin variaciones significativas.